TOMOGRAFÍA COMPUTADA DE TÓRAX

HALLAZGOS:
Árbol traqueo-bronquial principal permeable. Parénquima pulmonar sin imágenes de condensación. Persisten pequeños nódulos pulmonares en planos lóbulo medio y língula, compatibles con linfonodos, sin variaciones significativas. No han aparecido nuevos nódulos pulmonares. Corazón de tamaño normal. Calcificaciones coronarias. No se observa derrame pericárdico. Grandes vasos mediastínicos sin cambios. Raiz aórtica con diámetro de 40 mm. Clips quirúrgicos mediastínicos anteriores, asociado a discreto aumento de atenuación del tejido adiposo adyacente y algunos nódulos con densidad de partes blandas residuales. No se observan masas mediastínicas o linfonodos aumentados de tamaño. No se observa derrame pleural. Esqueleto torácico sin lesiones óseas destructivas. Lesiones hipodensas de aspecto quístico del hígado.

IMPRESIÓN:
Cambios postquirúrgicos del mediastino anterior Pequeños nódulos pulmonares bilaterales sin cambios. Leve dilatación de la raíz aórtica. Ateromatosis coronaria.